Tomografía computada de tórax

Hallazgos:
Tráquea y bronquios principales permeables. No se identifican focos de condensación. Se han resuelto el foco de vidrio esmerilado del segmento posterior del lóbulo superior derecho y el foco de condensación nodular del segmento superior del lóbulo inferior izquierdo. No se observan nódulos pulmonares sospechosos. Superficies pleurales y pericardio sin alteraciones significativas. Grandes vasos mediastínicos permeables. Algunas placas ateromatosas hipodensas en el arco y aorta descendente. Corazón de tamaño normal. Reservorio de quimioterapia en el plano subcutáneo de la región pectoral izquierda, con catéter con extremo distal en vena cava superior. El compromiso osteoblástico difuso de similares características que en estudio previo. Prótesis mamarias, con disminución de volumen de la prótesis izquierda, sin cambios. Nódulos tiroideos bilaterales no visualizados en estudio anterior

Impresión diagnóstica:
Examen sin evidencia de diseminación torácica. Resolución de los focos inflamatorios en vidrio esmerilado y de condensación nodular. Nódulos tiroideos de reciente aparición. Pudieran caracterizarse con ecografía. Resto del examen sin nuevos hallazgos.